TC de tórax
Hallazgos: Árbol tráqueo-bronquial principal permeable. No se observan focos de condensación. Opacidad nodular en vidrio esmerilado en segmento inferior de la língula, sin cambios respecto a estudio previo. No se observa nódulo sólido descrito anteriormente en el lóbulo superior izquierdo. Persiste banda parenquimatosa en el lóbulo superior derecho, sin cambios. Se han agregado dos focos en vidrio esmerilado periféricos, también lingular inferior más a caudales que el descrito previamente. Han aparecido opacidades reticulares en ambos lóbulos inferiores, en sus segmentos posteriores. No se identifican bronquioloectasias por tracción en forma categórica. No se observa panal. Quiste con contenido aéreo de 10 mm en segmento basal lateral derecho. No se identifica nódulos mayores de 4 mm. Superficies pleurales y pericardio sin alteraciones. Corazón de tamaño normal. Ateromatosis cálcica aórtica. Tronco de la arteria pulmonar de calibre normal, mide 20 mm de diámetro. Linfonodos mediastínicos paraaórticos de mayor tamaño que en estudio anterior, de hasta 9 mm. Adenopatía hiliar izquierda de 13 mm. Esqueleto óseo torácico con imágenes escleróticas en algunos cuerpos vertebrales dorsales sin cambios respecto a estudio previo. Calcificaciones en mama derecha sin cambios.
Impresión: Opacidades en vidrio esmerilado y reticulares de reciente aparición sospechosas de toxicidad por quimioterapia Adenopatías mediastínicas e hiliar izquierda.